Tomografía computada de tórax
Descripción de hallazgos: Árbol traqueo-bronquial principal permeable. Pulmones adecuadamente insuflados, sin imágenes de condensación. Escasas y muy tenues opacidades en vidrio esmerilado en la periferia de ambos campos. Escasas bandas atelectásicas en bases. Pequeño nódulo de 3 mm de diámetro (imagen 195), inespecífico. Superficies pleurales y pericardio sin alteraciones. Corazón de tamaño normal. Grandes vasos mediastínicos de trayecto y calibre normales. Linfonodos mediastínicos de tamaño normal. Esqueleto torácico sin lesiones.
Impresión diagnóstica: Se han resuelto casi completamente las opacidades pulmonares bilaterales descritas, persistiendo sólo escaso vidrio esmerilado en la periferia de ambos campos pulmonares.